TC DE TÓRAX

HALLAZGOS:
Árbol traqueo-bronquial principal permeable. En la periferia del segmento lateral del lóbulo medio se identifican algunos nódulos centrolobulillares agrupados, algunos con distribución en “árbol en brote” asociado a impactación mucosa de bronquiolos de dicho segmento. No se visualiza de forma categórica engrosamiento parietal bronquial o bronquiolar. No se observa imágenes de condensación. Superficie pleural y pericardio sin alteraciones. Corazón de tamaño normal. Grandes vasos mediastínicos de calibre y trayecto conservado. No se observa linfonodos mediastínicos aumentados de tamaño. Esqueleto torácico sin lesiones traumáticas ni infiltrativas evidentes.

IMPRESIÓN DIAGNÓSTICA:
Signos de bronquiolitis infecciosa en el lóbulo medio. Se sugiere controlar.